Informe de TC de tórax
Descripción de hallazgos: Árbol traqueo-bronquial principal permeable. Enfisema paraseptal y centrolobulillar , de predominio hacia los ápices. Pequeñas opacidades nodulares parénquimatosas mal definidas, , en ambos lóbulos inferiores, con algunas zonas de aumento de atenuación en vidrio esmerilado adyacentes. Atelectasia subsegmentaria basal posterior derecha. Superficies pleurales y pericardio sin alteraciones. Corazón de tamaño normal. Grandes vasos mediastínicos de trayecto y calibre normales. Ateromatosis calcificada del cayado y vasos supraaórticos. Adenopatía paratraqueal superior derecha, mide 10 mm. Esqueleto torácico sin lesiones traumáticas ni infiltrativas evidentes.
Impresión diagnóstica: Enfisema pulmonar Los hallazgos descritos en el parénquima pulmonar pueden estar un contexto inflamatorio-infeccioso.. Adenopatía mediastínica paratraqueal superior derecha, inespecífica. Ateromatosis calcifica aórtica y de vasos supraaórticos.